Hallazgos: Se obtiene adecuado contraste a nivel de arteria pulmonar. No se identifican defectos de llene endoluminales . El diámetro de la arteria pulmonar es de calibre normal, mide 18 mm. La relación entre el diámetro del ventrículo derecho y el diámetro del ventrículo izquierdo es menor a 1, tampoco se ve desviación del tabique interventricular hacia la izquierda. Aorta de trayecto y calibre normales. Cavidades cardíacas de características habituales. Leve derrame pericardico. Adenopatia madisastinica en ventana aorto pulmonar de 13 mm. Tráquea y bronquios principales permeables. Bandas atelectásicas planas basales derechas. Condensación asociado a pequeño derrame pleural y disminución de volumen en los segmentos basales del lóbulo inferior izquierdo.
Impresión: Examen negativo para tromboembolismo pulmonar actual. Condensación pulmonar basal izquierda asociada a leve derrame pleural. Bandas atelectásicas planas basales derechas. Leve derrame pericardico.